Informe de TC de tórax
Descripción de hallazgos: Árbol traqueo-bronquial principal permeable. Grandes vasos mediastínicos de trayecto y calibre normales. Nódulo solido de 3 mm en el segmento lateral del LII (imagen 102), sin cambios No se observan adenopatías mediastínicas Superficies pleurales y pericardio sin alteraciones. Corazón de tamaño normal. Catéter de QMT con extremo distal en aurícula derecha.
Impresión: Pequeño nódulo pulmonar de naturaleza indeterminada, sin cambios